TC DE TÓRAX
DESCRIPCIÓN DE HALLAZGOS: Examen técnicamente adecuado, con buena opacificación de la arteria pulmonar y sus ramas. No se observa defectos de llene en el árbol arterial pulmonar compatibles con trombos. Tronco de la arteria pulmonar de calibre normal, mide 23 mm de diámetro. Cámaras cardiacas de tamaño conservado, con relación VD/VI < 1. No se observa trombos intracavitarios. Calcificaciones en arterias coronarias. Restantes vasos mediastínicos de calibre normal. Placas ateromatosas parcialmente calcificadas en arco y porción descendente de la aorta. No se observan linfonodos mediastínicos mayores de 10 mm. Algunos linfonodos axilares bilaterales menores de 10 mm pero de morfología redondeada. Superficies pleurales y pericardio sin alteraciones. Árbol traqueo-bronquial principal permeable. Pulmones adecuadamente insuflados, sin imágenes de condensación ni nódulos sospechosos. Tenues micronódulos centrolobulillares periféricos en los lóbulos superiores, con aspecto de bronquiolitis respiratoria. Esqueleto torácico sin lesiones destructivas ni infiltrativas.
IMPRESIÓN DIAGNÓSTICA: Examen sin evidencias de tromboembolismo pulmonar. Ateromatosis aortocoronaria.